Hallazgos: Árbol traqueo bronquial principal.permeable. Bronquiectasias en el lobulo superior derecho Tronco de la arteria pulmonar dilatado, alcanzando 3.4 cm de diámetro. Abundantes placas calcificadas en las paredes aórticas. No se observa linfonodos mediastínicos aumentados de tamaño. Cámaras cardíacas aumentadas de tamaño. Electrodo en ventrículo derecho. Electrodos marcapaso en ventrículo derecho. Insuflación pulmonar adecuada. No se observa focos de condensación ni nódulos pulmonares. Finas imágenes lineales y nodulillares de aspecto residual en el lóbulo inferior derecho. Calcificaciones en el plano de la válvula aórtica. Calcificaciones en arterias coronarias.